Informe de TC de tórax

Hallazgos:
Vía aérea principal permeable. No se observa focos de condensación. Nódulo sólido de 8 mm en el segmento basal posterior del lóbulo inferior izquierdo (descrito previamente de 7 mm.). No se identifica otros nódulos. No se observa derrame pleural. Superficies pleurales lisas. Grandes vasos mediastínicos permeables y de calibre conservado. Corazón de tamaño normal. Linfonodos mediastínicos de tamaño normal Extensa masa sólida mamaria izquierda que alcanza el plano cutáneo, concordante con diagnóstico de referencia. Lesión esclerótica e insuflante del arco posterior de la décima costilla izquierda, ya descrita en examen previo. No se identifica otras lesiones destructivas en el esqueleto torácico.

Impresión:
Nódulo pulmonar izquierdo sin variaciones significativas de tamaño. Lesión ósea esclerótica costal izquierda de aspecto secundario.